TC de tórax
Descripción de hallazgos: Vía aérea principal permeable. No se observa focos de condensación ni nódulos pulmonares de carácter sospechoso. Tampoco derrame pleural. Grandes vasos mediastínicos permeables. El tronco arterial pulmonar levemente dilatado, mide 31 mm. Corazón de tamaño normal. No se observa derrame pericárdico. Sin lesiones óseas de carácter agresivo. No se observaron adenopatías.
Impresión diagnóstica: Leve dilatación de la arteria pulmonar.